Hallazgos:
Se logra adecuado contraste a nivel de arteria pulmonar y ramas segmentarias. No se observan defectos de llene sugerentes de trombos. Árbol traqueo-bronquial principal permeable. Persiste de similar cuantía derrame pleural bilateral, mayor a derecha, con engrosamiento y realce de la pleura parietal. Atelectasias redondas en ambos lóbulos inferiores sin cambios significativos, No se observan nódulos mayores de 4 mm. Corazón de tamaño normal. Válvula aortica protésica, cambios post quirúrgicos coronarios y electrodos pericárdicos sin variaciones. Grandes vasos mediastínicos de trayecto y calibre normales. Placas de ateroma calcificas aórticas. No se observan adenopatías mediastínicas. Calcificaciones hiliares derechas y subcarinales. Cambios postquirúrgicos de esternotomia con suturas metálicas continuas.

Impresión:
Examen sin evidencia de tromboembolismo pulmonar. Derrame pleural organizado y atelectasias redondas bilaterales sin cambios significativos respecto a examen previo.